INFORME DE TC DE TÓRAX
HALLAZGOS: Tráquea y bronquios permeables, de calibre normal. Enfisema pulmonar sin cambios. Numerosos nódulos pulmonares bilaterales mayor en lóbulos superiores que no presentan cambios de morfología ni tamaño al comparar con estudio anterior. En particular el nódulo del segmento superior del lóbulo inferior derecho no presenta variaciones. No se observa derrame pleural. Corazón y grandes vasos sin cambios. Linfonodos hiliares y mediastínicos aumentados de tamaño, sin variaciones desde el año 2011.
IMPRESIÓN: Signos de silicosis. Nódulos pulmonares y adenopatías mediastínicas sin cambios al comparar con estudios previos.